TC de tórax
Descripción de hallazgos: Árbol traqueobronquial principal permeable. Algunas secreciones en la tráquea. No se observa focos de condensación ni nódulos pulmonares sospechosos. Atelectasias parciales de los lóbulos inferiores. No se observa derrame pleural ni pericárdico. Corazón levemente aumentado de tamaño. Extensas calcificaciones del anillo mitral y de la válvula aórtica. Ateromatosis calcificadas en la aorta torácica, vasos supraaórticos y arterias coronarias, con disminución de calibre mayor del 50% del segmento proximal de la arteria subclavia izquierda. El tronco de la arteria pulmonar mide 30 mm de diámetro. Catéter venoso central con extremo distal a la vena cava superior. Linfonodo paratraqueal derecho de 9 mm. Esqueleto torácico sin evidencia de lesión infiltrativa. Secuelas de fracturas costales derechas. Pequeña hernia hiatal por deslizamiento.
Impresión diagnóstica: Leve cardiomegalia. Signos de valvulopatía mitroaórtica. Ateromatosis aórtica, de vasos supraaórticos y arterias coronarias. Atelectasias bibasales. Pequeña hernia hiatal.